Informe de TC de tórax

Descripción de hallazgos:
Árbol traqueo bronquial principal permeable. Nódulo sólido a nivel del lobulo inferior derecho, de 8 mm de diámetro mayor, retrospectivamente ya presente en estudio previo y sin variación significativa. Nodulo subpleural de 3 mm en segmento apical del LSD (no incluido en estudio previo). Bandas atelectasicas subsegmentarias apicales bilaterales de aspecto cicatricial. Grandes vasos mediastínicos de calibre y trayecto conservado. Como variante anatómica se observa origen común del tronco arterial braquicefalico derecho y arteria carótida común izquierda. No se observan linfoadenopattías aumentadas de tamaño. Corazón de tamaño normal. Superficies pleurales y pericárdica sin alteraciones. No se observa derrame pleural. Esqueleto torácico sin alteraciones.

Impresión diagnóstica:
Nódulos pulmonares indeterminados, el de mayor tamaño no ha variado en un año.